TOMOGRAFÍA COMPUTADA DE TÓRAX

HALLAZGOS:
Árbol traqueo bronquial principal permeable. Banda atelectásicas subsegmentarias basales derechas. Moderado derrame pleural izquierdo con atelectasia pulmonar adyacente, sin signos de organización. No se observan nódulos pulmonares mayores de 3 mm. Corazón de tamaño normal. Calcificaciones en el anillo de la válvula mitral y en la válvula aórtica. Aorta elongada, de calibre normal, con ateromatosis calcificada. Resto de los grandes vasos mediastínicos de calibre y trayecto normales. Ateromatosis coronaria. Calcificaciones valvulares aórtica y mitral. No se observa linfonodos mediastínicos aumentados de tamaño. Esqueleto torácico sin lesiones infiltrativas evidentes. Discreto acuñamiento anterior de cuerpos vertebrales dorsales medios.

IMPRESIÓN DIAGNÓSTICA:
Sin evidencias de lesión neoplásica intratorácica. Moderado derrame pleural izquierdo sin signos de organización, y atelectasia basal izquierda. Ateromatosis aortocoronaria. Calcificaciones valvulares aórtica y mitral.